Descripción de hallazgos:
Examen técnicamente adecuado, con buena opacificación de la arteria pulmonar y sus ramas, sin embargo con artefacto de movimiento hacia las bases. Dudoso defecto de llene central, en la rama para el segmento basal anterior del lóbulo inferior derecho. No se observan otros defectos de llene en el árbol arterial pulmonar compatibles con trombos. Tronco de la arteria pulmonar de 23 mm de diámetro. Cámaras cardiacas de tamaño conservado, con relación VD/VI < 1. Grandes vasos mediastínicos sin alteraciones. No se observan linfonodos mediastínicos aumentados de tamaño. Superficies pleurales y pericardio sin alteraciones. Árbol traqueo-bronquial principal permeable. No se observan de condensación ni nódulos mayores de 6 mm. Atelectasias subsegmentarias bibasales. Esqueleto torácico sin lesiones. Espondilosis dorsal.

Impresión diagnóstica:
Dudoso defecto de llene central basal anterior derecho, que puede corresponder a artefacto de movimiento o tromboembolismo pulmonar. No se observan signos de sobrecarga ventricular ni hipertensión pulmonar.